Informe de TC de tórax

Descripción de hallazgos:
Árbol traqueo-bronquial principal permeable. No se identifica imágenes de condensación ni nódulos sospechosos. Superficies pleurales y pericardio sin alteraciones. Corazón de tamaño normal. Grandes vasos mediastínicos de calibre y trayecto conservado. Ateromatosis parcialmente calcificada del arco aórtico y aorta descendente. No se identifica linfonodos mediastínicos aumentado de tamaño. Esqueleto torácico sin lesiones óseas traumáticas ni destructivas evidentes. Espondilosis dorsal multisegmentaria. Bocio multinodular, el nódulo más grande se encuentran en el lóbulo tiroideo derecho, es hipodenso y mide 13 mm.

Impresión:
Estudio sin evidencias de metástasis de primario conocido. Ateromatosis aórtica. Bocio multinodular.